DESCRIPCIÓN DE HALLAZGOS:
Examen con buena opacificación de la arteria pulmonar y sus ramas, pero con artefacto de movimiento cardiaco y respiratorio. Se observa un defecto de llene central y dilatación en la rama segmentaria apicoposterior del lóbulo superior izquierdo, con extensión a rama subsegmentaria. Tronco de la arteria pulmonar de 24 mm de diámetro. Corazón aumentado de tamaño, con adecuada relación VD/VI (menor a 1). Pericardio sin alteraciones. Aorta de calibre normal, con placas de ateroma calcificadas. No se observan linfonodos mediastínicos aumentados de tamaño. Derrame pleural bilateral leve, mayor a derecha. Árbol traqueo-bronquial principal permeable. Tubo endotraqueal ubicado a 18 mm de la carina. Pequeño foco de relleno alveolar de base pleural en el segmento apicoposterior del lóbulo superior izquierdo. Atelectasias subsegmentarias bibasales. Fracturas costales antiguas izquierdas de la 4ta, 5ta y 6ta costillas. Sonda enteral con segmento visible intragástrico. Catéter yugular derecho con extremo en vena cava superior. Ascitis leve.

IMPRESIÓN:
Tromboembolismo pulmonar segmentario izquierdo sin signos de sobrecarga ventricular derecha. Pequeño foco de relleno alveolar en LSI, que puede corresponder a infarto - hemorragia pulmonar. Cardiomegalia. Derrame pleural bilateral, de mayor cuantía a derecha. Ateromatosis cálcica aórtica.